TC de tórax
Hallazgos: Ha disminuido de tamaño significativamente la masa pulmonar derecha y la masa adenopática en región paratraqueal. Actualmente se observa imagen de partes blandas y atelectasia pulmonar de parte del segmento apical y anterior. Engrosamiento bronquial en el lóbulo superior derecho. Han disminuido significativamente de tamaño las adenopatías mediastínicas paratraqueales y pre-vasculares así como también han disminuido la tamaño las adenopatías hiliares. Actualmente se visualiza una adenopatía grande para aórtica que mide 4.3 x 2.6 cm. y que no estaba presente en estudio anterior. En el resto del parénquima pulmonar visualizado no se observan nódulos ni focos de condensación, solo algunos focos de vidrio esmerilado en lóbulo inferior derecho, inespecífico. No se observa derrame pleural. Grandes vasos mediastínicos de trayecto y calibre conservado. Corazón de tamaño normal. Pericardio con leve cantidad de líquido . Glándulas suprarrenales normales. No se observan lesiones óseas.
Impresión: Ca pulmonar en tratamiento. Disminución de tamaño de la masa pulmonar y mediastínica descrita en estudio previo. Disminución del tamaño de la mayoría de las adenopatías mediastínicas. Adenopatía para aórtica izquierda, no presente en estudio previo. /addendum 20-Dec-12 Addendum creado por [NOMBRE] Addendum: Se revisa el examen y se constata la presencia de una adenopatía supraclavicular derecha de 32 mm que no estaba presente en estudio previo de Enero.